TOMOGRAFÍA COMPUTADA DE TÓRAX

HALLAZGOS:
Pulmones poco insuflados. Árbol traqueo-bronquial principal permeable. Aumento de tamaño de la masa sólida del segmento superior del lóbulo inferior izquierdo, actualmente mide 32 mm en su diámetro mayor (antes 24 mm). También han aumentado levemente de tamaño los focos de condensación con broncograma aéreo que comprometen los segmentos superiores y basal medial del lóbulo inferior derecho así como el foco de condensación adyacente a la masa del lóbulo inferior izquierdo, agregándose nuevas imágenes de condensación en el segmento medial del lóbulo inferior izquierdo y una opacidad nodular subpleural basal lateral derecha. Enfisema sin cambios significativos. Se ha agregado derrame pleural bilateral laminar, mayor a derecha. Corazón de tamaño normal. Grandes vasos mediastínicos de calibre y trayecto conservados. Placas ateromatosas hipodensas parcialmente calcificadas en aorta torácica, con algunas de superficie irregular en el arco aórtico. Troncos supraaórticos permeables, con placas ateromatosas con imagen de placa vulnerable en origen de la arteria subclavia izquierda, sin cambios. Significativo aumento de tamaño de la adenopatía paratraqueal superior derecha, actualmente corresponde a un conglomerado adenopático - masa de 59 mm (antes 26 mm), que contacta ampliamente la pared anterolateral derecha de la tráquea y parte de la vena cava inferior, infiltra y disminuye de calibre el bronquio fuente derecho y amputa la rama de la arteria pulmonar para el lóbulo superior derecho. Aumento de tamaño de las pequeñas adenopatías en cadenas mamarias internas en forma bilateral, con las de mayor tamaño a izquierda que miden hasta 6 mm. Persisten las adenopatías hiliar izquierda, supraclavicular izquierda, retrocurales bilaterales y subcarinales sin variación significativa. Se han agregado nuevas lesiones óseas de aspecto secundario en cuerpos vertebrales son de T1 y C5 y C6. Lesión ósea de aspecto secundario y fractura en cuerpo vertebral de T8 con fijación posterior transpedicular, sin cambios.

IMPRESIÓN:
Aumento de tamaño la masa pulmonar en lóbulo inferior izquierdo. Significativo aumento de tamaño de las adenopatías paratraqueales superiores derechas, actualmente con las características de una masa - conglomerado adenopático con compromiso tráqueo-bronquial y vascular del hilio pulmonar derecho. Progresión de los focos de condensación en las regiones basales y mediales de los lóbulos inferiores ¿neumonia organizada versus progresión de su enfermedad?. Aumento de tamaño de las adenopatías en cadenas mamarias internas. Se ha agregado leve derrame pleural bilateral. Ateromatosis aórtica y de troncos supraaórticos, con placas de aspecto vulnerable en arco aórtico y origen de la arteria subclavia izquierda. Se han agregado lesiones óseas de aspecto metastásico en cuerpos vertebrales cervicales bajos y en T1.